TC de tórax
Antecedentes clínicos: Disección del tronco celíaco, arteria hepática y esplénica. Obs vasculitis.
Descripción de hallazgos: Aorta torácica de trayecto y calibre conservado, sin engrosamientos parietales o lesiones periaórticas. La aorta ascendente mide 34 mm y la descendente 27 mm. Troncos supraaórticos permeables, sin engrosamientos parietales, de calibre normales. Arteria pulmonar de calibre conservado, sin evidencia de trombos, estenosis o dilatación. Corazón de tamaño normal. Linfonodos mediastínicos e hiliares de tamaño conservado. Tráquea y bronquios permeables. Enfisema pulmonar de predominio paraseptal en las regiones superiores. Tenue aumento de atenuación en vidrio esmerilado centrolobulillar en las regiones superiores. Superficies pleurales normales. Estructura ósea sin lesiones destructivas o infiltrativas.
Impresión: Examen sin hallazgos sugerentes de una vasculitis en el tórax. Enfisema pulmonar y signos de bronquiolitis respiratoria.